TOMOGRAFÍA COMPUTADA DE TÓRAX

ANTECEDENTES CLINICOS: ¿Neo pulmonar? Asma. LCFA. Árbol tráqueo bronquial principal permeable. Se evidencia leve engrosamiento de las paredes bronquiales en región perihiliar. Pequeño nódulo pulmonar calcificado de aproximadamente 3 mm localizado en segmento basal posterior del lóbulo inferior derecho. Opacidad lineal de aspecto cicatricial a nivel periférico del segmento basal antero medial del lóbulo inferior izquierdo. Tenue aumento de la densidad de ambos campos pulmonares, en vidrio esmerilado, de aspecto inespecífico, posiblemente por hipo insuflación. No se evidencia neumotórax ni derrame pleural. Grandes vasos mediastínicos de calibre y trayecto conservado. Se evidencia múltiples placas de ateroma calcificado a nivel de la aorta, algunas de estas presentan ulceraciones, extendiéndose este compromiso hasta la aorta abdominal, donde se evidencia una dilatación a nivel infrarrenal. Calcificación de válvula mitral, asociado a dilatación de aurícula izquierda. Se evidencia aplastamiento vertebral de cuerpos T4, T5 y T7, sin compromiso de muro posterior.

IMPRESIÓN:
Extensa ateromatosis aórtica con placas calcificadas y ulceradas. Aplastamiento vertebral de cuerpos de T4, T5 y T7. Calcificación de anillo valvular mitral asociado a dilatación auricular izquierda.